Informe de TC de tórax
Antecedentes: Obs neoplasia de colon, síndrome consuntivo.
Descripción de hallazgos: Tráquea y bronquios de calibre normal, permeables. Engrosamiento leve difuso de la pared bronquial. Engrosamiento intersticial periférico bibasal asociado a leve retículo y aisladas bronquiolectasias por tracción. No se observa panal. Áreas de vidrio esmerilado parcheados perihiliar bilateral en lóbulos superiores. No se observa áreas de condensación ni lesiones nodulares sospechosas. Nódulos calcificados bilaterales, benignos. No hay evidencias de derrame pleural. Corazón aumentado de tamaño, con dilatación ventricular izquierda. Cambios postquirúrgicos de revascularización miocárdica. Hipodensidad subendocárdica ventricular izquierda medioapical, que corresponde a cicatriz de infarto. Arteria pulmonar de calibre normal. Aorta de calibre y trayecto normales, con placas de ateroma calcificadas en las paredes. Placa hipodensa subclavia izquierda que determina estenosis menor del 50%. Linfonodos calcificados en mediastino. No se observa adenopatías. Adherencia pericárdica a nivel del tracto salida del VD en esternón. No se identifican lesiones óseas destructivas. Cambios degenerativos dorsales. Acuñamiento anterior de cuerpos vertebrales dorsales y lumbares superiores. Cerclajes esternales en buena ubicación. Fracturas consolidadas costales bilaterales.
Impresión diagnóstica: Engrosamiento intersticial basal que puede corresponder a enfermedad intersticial difusa. Vidrio esmerilado en lóbulos superiores, posiblemente en contexto de edema pulmonar en resolución. Cicatriz de infarto asociado a dilatación ventricular izquierda. Cambios postquirúrgicos de revascularización miocárdica. Ateromatosis aórtica y de troncos supraaórticos.